Informe de TC de tórax
Hallazgos: Cambios postquirúrgicos de la raíz de la aorta y la aorta ascendente, identificándose morfología valvular tricuspídea, con aumento de las calcificaciones y engrosamiento de velos y prótesis tubular de la aorta ascendente, la cual presenta un diámetro actual de 32 mm. Los diámetros de la raíz aórtica son: Anillo 28 Senos 34 Unión seno tubular 30. Arterias coronarias de origen convencional, sin lesiones obstructivas proximales. No se observa seudoaneurisma Aorta torácica permeable, de calibre normal, no se observan flaps de disección, hematomas intramurales, engrosamiento parietal ni úlceras. Leve ateromatosis cálcica del arco aórtico y aorta descendente. Vasos supraaórticos permeables, de calibre normal. Arco aórtico con origen conjunto de innominada y carótida izquierda, el diámetro del arco en el segmento trasverso es de 26 mm. Aorta descendente torácica con diámetro homogéneo de 25 mm. Corazón de tamaño normal, no se observa derrame pericárdico. Cables de estimulación epipericárdica. Tronco de la arteria pulmonar de calibre normal, mide 25 mm. No se identifican defectos de llene sugerentes de trombos. No se observan linfonodos mediastínicos aumentados de tamaño. Vía aérea principal permeable. No se observan focos de condensación, nódulos sospechosos, derrame pleural ni neumotórax. Alambres de esternotomía continuos. No se observan lesiones óseas de aspecto agresivo.
Impresión: Cambios post quirúrgicos de aorta descendente, sin evidencia de complicación. Esclerosis cálcica aórtica. Ateromatosis aórtica.